TC de tórax

Descripción de hallazgos:
Examen técnicamente adecuado, con buena opacificación de la arteria pulmonar y sus ramas. No se observan defectos de llene en el árbol arterial pulmonar compatibles con trombos. Cámaras cardiacas de tamaño conservado, con relación VD/VI < 1. Grandes vasos mediastínicos de calibre normal. No se identifican adenopatías. No se observa derrame pleural ni pericárdico. Vía aérea principal permeable. Focos condensación en los lóbulos inferiores, predominantemente en los segmentos superior a derecha y basal-posterior a izquierda, y otro de menor tamaño en la língula. Atelectasias subsegmentarias bibasales, mayores a izquierda. Esqueleto torácico sin lesiones traumáticas ni destructivas. Tejido adiposo properitoneal con contenido aéreo, posiblemente dentro de contexto postquirúrgico reciente.

Impresión diagnóstica:
Examen sin evidencia de tromboembolismo pulmonar. Neumonía multifocal, con patrón atípico para COVID-19.